Descripción de hallazgos:
Tráquea y bronquios fuentes de trayecto y calibre conservado, permeables. Linfonodos mediastínicos e hiliares . Corazón de tamaño normal, sin derrame pericárdico. Estructuras vasculares mediastínicas de aspecto conservado. Opacidades pulmonares bilaterales caracterizadas por patrón de atenuación en vidrio esmerilado asociado a bronquiectasias y bronquioloectasias por tracción, con compromiso predominante en las bases. En algunas zonas se observa respeto subpleural. No se observa panalización, nódulos centrolobulillares ni patrón en mosaico. No se observan nódulos ni masas. No hay signos de derrame pleural ni neumotórax. Pequeña hernia hiatal sin signos de complicación.